Tomografía computada de tórax
Hallazgos: Arbol traqueobronquial principal permeable. No se observan focos de condensación pulmonar, signos de derrame pleural ni neumotórax. Persisten los múltiples nódulos pulmonares bilaterales de entre 2 y 7 mm, sin aumento de tamaño. El nódulo en vidrio esmerilado de 1 cm del lóbulo superior derecho tampoco presenta variaciones. No se observan nuevas lesiones. No hay adenopatías mediastínicas. Corazón de tamaño normal. No se observa derrame pericárdico. Algunas calcificaciones parietales aórticas. Aorta y vena cava superior permeable.
Impresión: Nódulos pulmonares sin variaciones. Nodulo en vidrio esmerilado persistente. Se sugiere correlación histológica considerando la mayor posibilidad de lesión neoplásica para nódulos de estas características .